Tomografía computada de tórax
Descripción de hallazgos: Tráquea y bronquios principales permeables. En el parénquima, no se observan focos de condensación ni nódulos. Adyacente y contactando el tercio inferior del esófago, inmediatamente bajo el nivel de la aurícula izquierda, se observa una lesión hipodensa en los cortes sin contraste que mide 4,4 x 3,6 cm de diámetro, homogénea, que luego del uso de contraste endovenoso no presenta evidencias de captación en los cortes con uso de contraste tanto precoces como tardíos. Su densidad es de 40 UH. Tampoco se visualiza una cápsula definida, sólo la relacionada con la captación del pulmón adyacente. Esófago de calibre normal en los segmentos visibles y a la altura de la lesión el lumen se pierde imperceptiblemente. No se observan linfonodos mediastínicos aumentados de tamaño. Grandes vasos de configuración y calibre normal. Corazón sin alteraciones.
Impresión: Lesión en íntima relación con la pared del esófago en el tercio inferior, que por su comportamiento con el uso de contraste, impresiona corresponder a una lesión quística, con contenido proteinaceo en su espesor.